Informe de TC de tórax
Hallazgos: Tráquea y bronquios principales permeables. En el parénquima pulmonar no se observan focos de condensación ni signos de enfermedad intersticial. En la cisura mayor derecha se observa un pequeño nódulo de 4 mm de diámetro, que posiblemente corresponde a un linfonodo a este nivel. En el mediastino los grandes tienen configuración y calibre conservado. Corazón de tamaño normal. Linfonodos hiliares y mediastínicos de tamaño normal. No se observa adenopatías axilares, supraclaviculares ni cervicales.
Impresión: Examen sin hallazgos significativos.